Tomografía computada de tórax

Descripción de hallazgos:
Traquea y bronquios permeables, de calibre conservado. No se observan focos de condensación. Bandas atelectásicas subsegmentarias basales bilaterales. Nódulo pulmonar derecho que impresiona corresponder a un broncocele. No se observa derrame pleural. Grandes vasos de trayecto y calibre conservado. Ateromatosis aórtica y de arterias coronarias. Corazón de tamaño normal. Pericardio sin alteraciones. Linfonodos hiliares y mediastínicos levemente aumentados de tamaño. Vía venosa con extremo en vena cava superior.

Impresión:
Sin hallazgos sugerentes de un foco infeccioso pulmonar. Bandas atelectásicas subsegmentarias bilaterales. Linfonodos mediastínicos e hiliares aumentados de tamaño.